Informe de TC de tórax

Descripción de hallazgos:
Árbol traqueo-bronquial principal permeable. Pulmones sin imágenes de condensación ni nódulos sospechosos. Leve enfisema centrolobulillar de predominio en lóbulos superiores. Leve derrame pleural izquierdo. Corazón de tamaño normal. Pericardio sin alteraciones. Leve dilatación de la aorta ascendente, mide 42 mm y presenta una placa hipodensa ulcerada en su aspecto anterior. Restantes grandes vasos mediastínicos de trayecto y calibre normales. Placas ateromatosas parcialmente calcificadas aórticas y de vasos supraaórticos. No se observa linfonodos mediastínicos aumentados de tamaño. Puentes óseos entre los 6° y 7° arcos costales bilaterales. Cambios postquirúrgicos de ascenso de asa de colon, que transcurre en situación retroesternal.

Impresión diagnóstica:
Leve enfisema pulmonar. Leve derrame pleural izquierdo. Dilatación de la aorta ascendente con placa ateromatosa ulcerada. Ateromatosis aórtica.